TOMOGRAFÍA COMPUTADA DE TÓRAX
HALLAZGOS: Árbol tráqueo-bronquial principal permeable. Pulmones con múltiples nódulos sólidos bilaterales de distribución al azar, algunos de bordes espiculados, el mayor de 16 mm en lóbulo medio, con aspecto de implantes secundarios. Uno de ellos en el lóbulo superior izquierdo se encuentra cavitado. Bandas atelectásicas bibasales No se observan imágenes de condensación ni derrame pleural No se observa linfonodos mediastínicos aumentados de tamaño. Marcada disminución de calibre de la vena innominada asociado a leve desarrollo de circulación colateral en mediastino y pared torácica. Restantes vasos mediastínicos de trayecto y calibre normal. Placas ateromatosas aórticas calcificadas. Aumento de tamaño de la aurícula derecha. Marcapasos bicameral en región subclavia izquierda con electrodos localizados en aurícula y ventrículo derechos.
IMPRESIÓN DIAGNÓSTICA: Nódulos pulmonares bilaterales compatibles con implantes secundarios. Signos de trombosis crónica de vena innominada. Ateromatosis aórtica. Cardiomegalia leve.